TC de tórax

Descripción de hallazgos:
Tráquea y bronquios principales permeables. Pulmones hipoinsuflados. Opacidades focales en vidrio esmerilado, que se modifican con cambios de posición, atribuíbles a fenómeno gravitatorio. Persisten nódulos sólidos bilaterales, sin variación de tamaño ni número. No se observan imágenes de condensación ni derrame pleural. Pleura y pericardio sin alteraciones. Corazón de tamaño normal. Grandes vasos mediastínicos y supraaórticos de trayecto y calibre normal. Persiste adenopatía prevascular, sin variaciones significativas. Esqueleto sin lesiones destructivas.

Impresión:
Nódulos pulmonares bilaterales, sin cambios. Adenopatía prevascular, sin cambios.